Tomografía computada de tórax
Hallazgos: Árbol traqueo-bronquial principal permeable. Leve engrosamiento bronquial difuso. Pulmones con opacidades en vidrio esmerilado, difusas, parcheadas y bilaterales periféricas y centrolobulillares con leve predominio en los lóbulos inferiores. Asociada a leve engrosamiento reticular fino difuso. Algunas opacidades son redondeadas. No se identifican nódulos pulmonares mayores de 5 mm de diámetro. Leve derrame pleural bilateral. Pericardio sin alteraciones. Corazón de tamaño normal. Grandes vasos mediastínicos de trayecto y calibre normales. Tronco arteria pulmonar de 24 mm de diámetro. Linfonodos mediastínicos de tamaño normal. Gran hernia hiatal por deslizamiento. Esqueleto torácico sin lesiones.
Impresión diagnóstica: Compromiso parenquimatoso pulmonar bilateral multifocal, altamente sugerente de corresponder a neumopatía CoVID 19. Leve derrame pleural bilateral. Hernia hiatal por deslizamiento.